Antecedentes clínicos:
TVP.

Descripción de hallazgos:
Adecuado contraste de la arteria pulmonar y sus ramas. Dilatación y defectos de llene centrales en ramas segmentarias y subsegmentarias apicales del lóbulo superior derecho, basales medial y posterior del lóbulo inferior derecho compatibles con trombos. Tronco arterial pulmonar de calibre normal. Corazón de tamaño normal, no se observa derrame pericárdico. Aorta torácica de calibre conservado. No se observa adenopatías. Aumento de tamaño difuso de la glándula tiroides, con discreta extensión al mediastino superior. No se observa derrame pleural. Vía aérea principal permeable. No se observa focos de condensación ni nódulos de carácter sospechoso. Esqueleto torácico sin lesiones destructivas o traumáticas.

Impresión:
Tromboembolismo pulmonar de aspecto agudo segmentario y subsegmentario derecho, sin signos de sobrecarga ventricular derecha. Bocio.